Informe de TC de tórax

Hallazgos:
Catéter venoso central subclavio derecho con extremo distal en aurícula derecha. Árbol traqueo-bronquial principal permeable. Pequeña imagen de condensación en segmento basal posterior del lóbulo inferior derecho. Se observan algunas bandas atelectásicas bibasales. Pequeños nódulos calcificados en ambos hilios. Superficies pleurales y pericardio sin alteraciones. Corazón de tamaño aumentado. Grandes vasos mediastínicos de trayecto y calibre conservados. Ateromatosis aortocoronaria. No se observan linfonodos mediastínicos aumentados de tamaño. Esqueleto torácico sin lesiones traumáticas ni infiltrativas evidentes.

Impresión diagnóstica:
Pequeño foco de condensación en el segmento basal posterior del lóbulo inferior derecho. Ateromatosis aortocoronaria.